Informe de TC de tórax

Hallazgos:
Tráquea y bronquios principales permeables. Tráquea en su tercio medio con divertículo de 8 mm con contenido aéreo. Atelectasias subsegmentarias en língula, lóbulo medio y lóbulos inferiores. Nódulo pulmonar de 19 x 11 x 11 mm en segmento basal medial del lóbulo inferior derecho, de bordes bien definidos, sin calcificaciones, que contacta la superficie pleural. Pequeñas áreas nodulares de atenuación en vidrio esmerilado del lóbulo superior izquierdo y lóbulos inferiores. Mínimo enfisema centrolobulillar. Bronquiectasias varicosas en el segmento superior del lóbulo inferior izquierdo y cilíndricas en el lóbulo medio. Sin derrame pleural ni pericárdico. Corazón de tamaño normal. No se observa adenopatías mediastínicas. Imagen nodular paratraqueal superior derecha de densidad líquido. Hernia hiatal por deslizamiento.

Impresión:
Sin evidencias de fibrosis pulmonar. Nódulo pulmonar del lóbulo inferior derecho, de naturaleza indeterminada. Pequeñas áreas de atenuación en vidrio esmerilado en ambos pulmones, inespecíficas. Bronquiectasias del segmento superior del lóbulo inferior izquierdo y del lóbulo medio. Hernia hiatal.